Hallazgos:
Vía aérea principal permeable. No se observa focos de condensación ni nódulos pulmonares de carácter sospechoso. Pequeño nódulo calcificado en el lóbulo inferior derecho, benigno. No se observa derrame pleural. Grandes vasos mediastínicos permeables y de calibre normal. Corazón de tamaño normal, no se observa derrame pericárdico. Presencia de tejido tímico en mediastino anterior, posiblemente por hiperplasia. Aumento de densidad de las partes blandas de la región cervical anterior e inferior, posiblemente post quirúrgico. No se identifica adenopatías. Sin lesiones óseas de carácter agresivo. Incurvación escoliótica de columna dorsal media de convexidad derecha y algunos cambios degenerativos en las plataformas superiores de cuerpos vertebrales dorsales inferiores.

Impresión diagnóstica:
Sin evidencia de diseminación torácica.